Hallazgos: Examen con artefacto de movimiento respiratorio. Hemidiafragma izquierdo ascendido. Árbol traqueo-bronquial principal permeable. Atelectasia subsegmentaria de aspecto crónico en língula superior. No se observa focos de condensación ni nódulos sospechosos. Superficies pleurales sin alteraciones. No se observa derrame pleural. Corazón aumentado de tamaño a expensas de las cavidades izquierdas. Ateromatosis aortocoronaria y de los vasos supraaórticos. Contenido hipodenso central en la vena cava superior, que se extiende hacía la aurícula derecha. Vena yugular interna derecha pequeña, con desarrollo de colaterales en la pared torácica, compatible con de trombosis crónica. El resto de los vasos mediastínicos de trayecto y calibre conservados. Tortuosidad de arterias carótidas No se observa linfonodos mediastínicos aumentados de tamaño. Catéter venoso central yugular izquierdo con extremo inferior en vena cava superior. Barras y tornillos de osteosíntesis posteriores en columna dorsocervical. Fractura por aplastamiento anterior del cuerpo vertebral T2. Persiste imagen esclerótica en el aspecto anterior del cuerpo vertebral T3. Resto de estructuras óseas sin evidencias de lesiones traumáticas ni infiltrativas. Imagen hipodensa nodular en el lóbulo tiroideo izquierdo de aproximadamente 8 mm.
Impresión: Trombo de aspecto reciente en vena cava superior, con extensión hacia aurícula derecha, posiblemente secundario a catéter. Trombosis venosa crónica yugular interna derecha. Cardiomegalia. Nódulo tiroideo a izquierda. Resto del examen sin cambios significativos.